Tomografía computada de tórax
Hallazgos: Árbol traqueo-bronquial principal permeable. . Pulmones adecuadamente insuflados, sin imágenes de condensación ni nódulos. Imágenes nodulares endobronquiales en el LM que correspoden a secreciones (desaparecen en control posterior) Superficies pleurales y pericardio sin alteraciones. Corazón de tamaño normal. Como variante anatómica la vena acigos desemboca en la vena hemiacigos, y esta última desemboca en la vena subclavia izquierda. Resto de grandes vasos mediastínicos de trayecto y calibre normales. Placa de ateroma cálcico en cayado aórtico. No se observan linfonodos mediastínicos aumentados de tamaño. Espondilosis dorsal
Impresión: Examen sin signos de diseminación torácica macroscópica de cáncer.